Informe de TC de tórax

Hallazgos:
Como hallazgo principal del estudio se observa ocupación con material de partes blandas, y la ausencia de flujo en la arteria axilar derecha y hacia distal. De arteria subclavia derecha, vertebral, el origen de ambas carótidas comunes y la subclavia izquierda se ven de calibre normal, sin áreas de estenosis. El segmento visible de ambas carótidas internas presenta placas de ateroma parcialmente calcificadas y leve estenosis. Aorta torácica de calibre y trayecto conservados en todos sus segmentos, algunas palcas ateromatosas aortocoronarias, leve en el troco celiaco y arterias renales proximales y distal a derecha. Medidas de la aorta: Segmento Medida (mm) Anillo valvular aórtico 33 Porción sinusal 35 Unión sino-tubular 31 Aorta ascendente proximal 35 Aorta ascendente distal 35 Arco aórtico transverso 34 Arco aórtico distal 33 Istmo 34 Aorta descendente 30 Aorta infradiafragmática 27 Aorta a la altura del tronco celíaco 28 Aorta a la altura de la arteria mesentérica superior 26 Aorta a la altura de las arterias renales 25 Aorta infrarrenal 24 Tronco de la arteria pulmonar de 28 mm de diámetro. Leve dilatación de la aurícula izqueirda, mide 33 mm2 de área., hipertrofia concéntrica severa del ventrículo izquierdo. Linfonodos mediastínicos de tamaño normal. Superficies pleurales y pericardio sin alteraciones. Árbol traqueo-bronquial principal permeable. No se identifican imágenes de condensación ni nódulos. Banda atelectásica subsegmentaria en el lóbulo inferior derecho Leve enfisema centrolobulillar. Esqueleto torácico sin lesiones. Espondilosis dorsal y algunos nódulos de Schmorl. Como hallazgo incidental se identifican múltiples imágenes hepáticas de aspecto quístico, de predominio en lóbulo izquierdo, la mayor de 24 mm. Se identifica un cálculo de 20 mm en la vesícula. También se identifica en el bazo múltiples lesiones cuneiformes avasculares, y otra en la corteza del riñón derecho, compatibles con infartos no recientes.

Impresión diagnóstica:
Oclusión completa de la arteria axilar derecha, de aspecto agudo. Secuelas de infartos viscerales en el bazo y riñón derecho. Ateromatosis aortica y de ramas viscerales. Hipertrofia de VI. Colelitiasis